HALLAZGOS: Examen técnicamente adecuado, con buena opacificación de la arteria pulmonar y sus ramas principales. No se observan defectos de llene en el árbol arterial pulmonar compatibles con trombos. Tronco de la arteria pulmonar de 23 mm y la aorta ascendente mide 30 mm de diámetro. Cámaras cardiacas de tamaño conservado, con relación VD/VI < 1. Grandes vasos mediastínicos sin alteraciones. No se observan linfonodos mediastínicos aumentados de tamaño. Bandas atelectásicas bibasales, con foco de condensación atelectásico del segmento basal lateral izquierdo Derrame pleural izquierdo con signos de loculación de hasta 21 mm de espesor, asociada a engrosamiento pleural izquierdo, que puede estar en contexto reactivo. Superficie de pericardio sin alteraciones. Contenido de semiluna en la tráquea que pudiera corresponder a secreción mucosa, sin obstrucción. Pulmones adecuadamente insuflados.
IMPRESIÓN DIAGNÓSTICA: Examen sin evidencias de tromboembolismo pulmonar. Bandas atelectásicas bibasales.Foco de condensación atelectásico basal izquierdo, asociado a derrame pleural izquierdo con signos de loculación.